Tomografía computada de tórax
Descripción de hallazgos: Árbol traqueo-bronquial principal permeable. Pulmones sin imágenes de condensación. Nódulos adosados a las superficies pleurales con caracteristicas de linfonodos intrapulmonares. No se observa nódulos pulmonares sospechosos. Corazón de tamaño normal. Pericardio sin alteraciones. Grandes vasos mediastínicos de trayecto y calibre normales. No se observan linfonodos mediastínicos aumentados de tamaño. Esqueleto torácico sin lesiones traumáticas ni destructivas, con algunos cambios degenerativos multisegmentarios.
Impresión: Pequeños nódulos pulmonares de aspecto benigno (linfonodos intrapulmonares).